Tomografía computada de tórax
Descripción de hallazgos: Examen limitado por quistes insuflación y espiración al momento de la adquisición. Árbol traqueo-bronquial principal permeable. Áreas en vidrio esmerilado bilaterales difusas, configurando un patrón en mosaico en ambos hemicampos pulmonares. Múltiples nódulos sólidos pulmonares bilaterales de hasta 30 mm. No se observa engrosamiento ni derrame pleural. Tampoco signos de neumotórax. Corazón levemente aumentado de tamaño. No se observa engrosamiento ni derrame pericárdico. Algunos linfonodos mediastínicos, todos menores a 10 mm. Grandes vasos mediastínicos y tabique calibre conservados. Múltiples nódulos hipodensos tiroideos bilaterales, el mayor de ellos de 30 mm a izquierda. Cambios degenerativos en columna dorsolumbar.
Impresión: Múltiples nódulos sólidos pulmonares bilaterales, impresiona corresponder a metástasis de primario conocido. Patrón en mosaico bilateral, que por este contexto de tipo insuflación. Nódulos tiroideos bilaterales, que se sugiere evaluar con ecografía en forma diferida.